TC DE TÓRAX
HALLAZGOS: Artefacto por movimiento respiratorio, que degrada la calidad de imagen. Árbol traqueo- bronquial principal permeable. Leve deformidad de la pared posterolateral izquierda de la tráquea superior, que impresiona dada por la impronta del esófago. No se observa imágenes de condensación. En el segmento medial del lóbulo medio, se observa imagen nodular en vidrio esmerilado de 15 mm de diámetro mayor (imagen 201, serie 1), que correspondería al nódulo descrito en examen previo. Leve a moderado enfisema pulmonar paraseptal y centrolobulillar. Superficies pleurales sin alteraciones. No se observa linfonodos aumentados de tamaño. Grandes vasos mediastínicos de calibre conservado. Ateromatosis cálcica de la aorta torácica. Calcificaciones coronarias. Corazón de tamaño normal. Nódulo tiroideo izquierdo de 20 mm. Esqueleto torácico sin lesiones destructivas.
IMPRESIÓN DIAGNÓSTICA: Nódulo en vidrio esmerilado del lóbulo medio, según los antecedentes persistente y de mayor tamaño, sospechoso de una lesión neoplásica. Enfisema pulmonar. Ateromatosis aortocoronaria. Nódulo tiroideo izquierdo.